Informe de TC de tórax
Descripción de hallazgos: Adecuado contraste de la arteria pulmonar y sus ramas, pequeño defecto de llenado en rama subsegmentaria apical del lóbulo superior derecho, compatible con trombo (imagen 290). La arteria pulmonar mide 30 mm. Cámaras cardíacas de tamaño normal. Moderado derrame pericárdico, con bolsillo anterior de 14 mm. Aorta permeable de calibre normal, con placas de ateroma parcialmente calcificadas parietales. No se observa derrame pleural ni adenopatías. Vía aérea principal permeable. Discreta dilatación bronquial cilíndrica basal derecha. No se observa focos de condensación ni nódulos pulmonares de carácter sospechoso. Tenues opacidades en vidrio esmerilado periféricas en segmento lateral del lóbulo medio y basal anterior del lóbulo inferior derecho, inespecíficas. No se observan lesiones óseas de carácter agresivo.
Impresión diagnóstica: Tromboembolismo pulmonar subsegmentario apical derecho, de aspecto agudo, sin signos de sobrecarga ventricular derecha. Moderado derrame pericárdico. Ateromatosis aórtica.